Hallazgos: Tráquea y bronquios permeables, de calibre conservado. Tenue enfisema centro lobulillar. En el lóbulo inferior derecho se visualizan tres nódulos que miden 8, 6 y 3 mm. de diámetro, homogéneos, de contornos bien definidos. No se observan focos de condensación. No se observa derrame pleural. Grandes vasos de trayecto y calibre conservado. Corazón de tamaño normal. Pericardio sin alteraciones. Linfonodos hiliares y mediastínicos normales. Glándulas suprarrenales normales. Quistes hepáticos de 7 y 23 mm. de diámetro. Fractura de clavícula izquierda estabilizada con placa y tornillo.
Impresión: Enfisema pulmonar. Nódulos pulmonares en el lóbulo inferior derecho de naturaleza indeterminada. Dado su tamaño se sugiere controlar en 3-6 meses con tomografía sin uso de contraste endovenoso.